INFORME DE TC DE TÓRAX

HALLAZGOS:
Bronquiectasias en la región medial del lóbulo inferior izquierdo, con atelectasia parcial de aspecto cicatricial de dicho lóbulo. No se identifica imágenes de condensación. Estabilidad de las pequeños nódulos pulmonares menores de 5 mm, el mayor de ellos ubicado en segmento anterior del lóbulo superior izquierdo, de 4 mm (imagen 147). No han aparecido nuevos nódulos. Leve derrame pleural derecho, de menor magnitud que en estudio previo. Derrame pleural laminar izquierdo. Pericardio sin alteraciones. Corazón de tamaño levemente aumentado. La vena pulmonar inferior izquierda es muy pequeña, mide 1,7 mm y hay algunas bronquiales prominentes menores de 2 mm que se dirigen hacia el lóbulo inferior izquierdo. Como variantes anatómicas se identifica la presencia de arteria subclavia derecha aberrante, nace a nivel del arco aórtico distal y pasa por detrás del esófago. Arteria carótida común y arteria vertebral derecha nacen de un tronco conjunto. Arteria vertebral izquierda nace directamente del arco aórtico. No se observa linfonodos mediastínicos mayores de 10 mm. Pequeña hernia hiatal por deslizamiento. Esqueleto torácico sin lesiones traumáticas ni infiltrativas. Bocio multinodular, sin cambios. Catéter de quimioterapia en hemitórax derecho, con extremo distal en vena cava superior.

IMPRESIÓN:
Pequeños nódulos pulmonares bilaterales estables. Atelectasia cicatricial y bronquiectasias en el LII. Leve derrame pleural derecho y laminar izquierdo. Bocio nodular.